Tomografía computada de tórax
Descripción de hallazgos: Árbol tráqueo-bronquial principal permeable. Grandes vasos mediastínicos de trayecto y calibre normal. Arteria pulmonar mide 32 mm a nivel de su bifurcación. Calcificaciones parietales de aorta y troncos supraaórticos. Pulmones bien insuflados, sin imágenes de condensación . Dos nódulos calcificados menores a 5 mm de naturaleza benigna, en segmento lateral de lóbulo inferior izquierdo. Atelectasias subsegmentarias basales izquierdas. No se observa derrame pleural. No se observa linfonodos mediastínicos aumentados de tamaño. Corazón de tamaño normal. Calcificaciones de arterias coronarias y válvula aórtica.
Impresión: Ateroesclerosis aortico supraaórtica y coronaria. Calcificaciones en la válvula aórtica. Aumento de calibre de la arteria pulmonar.